Hallazgos: Examen limitado por artefacto de movimiento respiratorio. Aorta torácica elongada y de calibre conservado en todos sus segmentos. Algunas placas de ateroma calcificadas en el cayado, aorta descendente y tercio proximal de arteria renales y pequeña placa hipodensa margina en el segmento infrarrenal visualizado. No se observan flaps de disección, dilataciones, estenosis ni hallazgos sugerentes de hematoma intramural. Tronco de la arteria pulmonar de 29 mm de diámetro.. Corazón de tamaño aumentado a expensas de ambas aurículas. VD/VI <1. Pericardio sin alteraciones. Electrodo de marcapasos unicameral en VD. Adenopatías pretraqueales con tendencia a formar conglomerado, de hasta 19 mm. Derrame pleural bilateral de leve cuantía, mayor a derecha Condensación atelectásica basal derecha. Enfisema paraseptal en ambos ápices Árbol traqueo-bronquial principal permeable. Pulmones poco insuflados sin imágenes de condensación ni nódulos. Esqueleto torácico sin lesiones.
Impresión: Examen negativo para síndrome aórtico agudo. Ateromatosis mixta de predominio cálcico en cayado y aorta descendente. Cardiomegalia, que asociado a derrame pleural bilateral podría estar en contexto de congestión pulmonar. Condensación atelectásica basal derecha. Incipiente enfisema pulmonar en segmentos apicales. Adenopatías pretraqueales.